Tomografía computada de tórax

Hallazgos:
Árbol traqueobronquial principal permeable. Impactaciones mucosas en la vía aérea distal del pulmón derecho. Ha aparecido un nódulo en vidrio esmerilado de 20 mm en el segmento posterior del lóbulo superior derecho (imagen 152). Nódulo en vidrio esmerilado de 3 mm en el segmento basal lateral del lóbulo inferior izquierdo (imagen 184), previamente de 4 mm. Opacidad focal en vidrio esmerilado en segmento lateral del lóbulo medio (imagen 187), de 8 mm, sin cambios. Resolución de opacidad en vidrio esmerilado del segmento apicoposterior de lóbulo superior izquierdo, persisten algunos nódulos centrolobulillares en los lóbulos superiores. Pleura y pericardio sin alteraciones. Grandes vasos mediastínicos de calibre normal. Calcificaciones de vasos coronarios. Corazón de tamaño normal. No observo linfonodos mediastínicos aumentados de tamaño, algunos están calcificados. Lesión esclerótica del aspecto lateral del 7mo arco costal derecha sin cambios. No se observan lesiones óseas de aspecto agresivo. Cambios degenerativos de columna dorsal. Pequeños nódulos hepáticos izquierdos de aspecto quístico.

Impresión diagnóstica:
Nódulo vidrio esmerilado de reciente aparición en el lóbulo superior derecho, de naturaleza indeterminada. Indispensable controlar. Resolución de los focos de vidrio esmerilado del lóbulo superior izquierdo. Resto sin cambios significativos.